Tomografía computada de tórax
Hallazgos: Árbol traqueo-bronquial principal permeable. No se observa focos de condensación. Los pequeños nódulos pulmonares bilaterales que se controlan no presentan cambios significativos (imágenes 187, 192, 211, 213, 215, 252, 256). Imagen nodular subpleural visualizada en estudio previo, actualmente impresiona corresponder un linfonodo subpleural de 5 mm (imagen 263) asociado fina banda atelectásica. Resolución de la opacidad en vidrio esmerilado y reticular bibasales descritas en examen previo. No se identifica derrame pleural ni engrosamientos nodulares. Corazón de tamaño normal. No se observa derrame pericárdico. Grandes vasos mediastínicos de calibre y trayecto normal. Origen conjunto de la arteria carótida común y del tronco braquiocefálico izquierdos, como variante anatómica. No se observa adenopatías mediastínicas, hiliares ni axilares. Tiroides levemente aumentada de tamaño. Esqueleto torácico sin lesiones traumáticas ni destructivas evidentes.
Impresión: Pequeños nódulos pulmonares bilaterales estables. Bocio leve. Resolución del retículo bibasal. Resto del estudio sin hallazgos significativos ni cambios que consignar.